TC de tórax
Antecedentes clínicos: Dificultad respiratoria en estudio. Observación tromboembolismo pulmonar.
Descripción de hallazgos: Adecuada opacificación de la arteria pulmonar y sus ramas principales, no identificando defectos de llene en el árbol arterial pulmonar sugerente de tromboembolismo. Corazón con adecuada relación de las cámaras ventriculares. VD / VI menor de 1. Pericardio fino, sin derrame. Moderado derrame pleural derecho y leve izquierdo, con densidad líquida y sin signos de loculación. A derecha se asocia a atelectasia casi completa del lóbulo inferior derecho y subsegmentarias en lóbulos medio y superior derecho. Atelectasias subsegmentarias en lóbulo inferior izquierdo. Grandes vasos mediastínicos de calibre normal. Tronco de la arteria pulmonar de 26 mm. Árbol traqueobronquial principal permeable. Artefacto de movimiento con limita parcialmente el examen, en este contexto no se identifican nódulos mayores de 5 mm ni focos de condensación. Linfonodos mediastínicos menores de 10 mm. Esqueleto torácico sin lesiones agresivas evidentes.
Impresión diagnóstica: Examen negativo para tromboembolismo pulmonar. Moderado derrame pleural derecho y leve izquierdo, con atelectasia casi completa lobar inferior derecha.